Antecedentes:
Control de cáncer de recto operado. Se compara con tomografía del 14/11/2018.

Hallazgos:
Vía aérea principal permeable. No se observan focos de condensación ni nódulos pulmonares de aspecto sospechoso. Las opacidades reticulares y áreas de atenuación en vidrio esmerilado subpleurales de predominio hacia el aspecto posterior en lobulos inferiores y subpleural en la lingula , asociado a bronquiolectasias por tracción, sin variación significativa con respecto a estudio previo. Se asocian a pequeñas calcificaciones nodulares en el intersticio. Atelectasias subsegmentarias en lóbulo inferior derecho. No se observan derrame ni engrosamientos pleurales. Grandes vasos mediastínicos de calibre normal. Corazón de tamaño normal. No se identifica derrame pericárdico. No se observan linfonodos mediastínicos aumentado de tamaño. No se identifican lesiones óseas de aspecto agresivo. reservorio quimioterapia pectoral derecho con extremo distal en vena cava superior.

Impresión:
Estudio sin evidencia de diseminación torácica de primario conocido. Enfermedad pulmonar difusa con escasos elementos de fibrosis, con patrón indeterminado para UIP, sin variación significativa con respecto estudio previo.